TC DE TÓRAX

HALLAZGOS:
Árbol tráqueo-bronquial principal permeable. Opacidades en vidrio esmerilado parcheadas difusas, de predominio periférico y basal, con algunos focos de condensación de similar distribución. No se observan nódulos sospechosos. Superficies pleurales y pericardio sin alteraciones. No se observa derrame pleural. Corazón de tamaño normal. No se observa derrame pericárdico. Tronco de la arteria pulmonar mide 34 mm. El resto de los grandes vasos mediastínicos presentan trayecto y calibre normal. Adenopatías paratraqueal inferior derecha y subcarinal de hasta 12 mm. Quiste renales bilaterales.

IMPRESIÓN:
Hallazgos altamente sospechosos de neumonía COVID-19. Patrón típico. Adenopatías mediastínicas, inespecíficas. Dilatación del tronco de la arteria pulmonar. Quiste renales bilaterales.